Descripción de hallazgos:
Examen técnicamente adecuado, con buena opacificación de la arteria pulmonar y sus ramas. No se observan defectos de llene en el árbol arterial pulmonar compatibles con trombos. Tronco de la arteria pulmonar de 23 mm de diámetro. Aumento de tamaño de la aurícula derecha, con relación VD/VI < 1. Grandes vasos mediastínicos sin alteraciones. Ateromatosis aortocoronaria. No se observan linfonodos mediastínicos aumentados de tamaño. Severo derrame pleural derecho que determina desplazamiento del mediastino hacia contralateral, con disminución de calibre del bronquio fuente y segmentarios a derecha, determinando atelectasia del lóbulo medio e inferior. Pericardio fino. Tenue vidrio esmerilado difuso en parénquima evaluable, sin foco de condensación ni nódulos sospechosos en éstas condiciones. Fractura por insuficiencia del cuerpo vertebral de T12, con leve disminución de más de un 90% de la altura en su aspecto anterior. Tiroides normosituada, con nódulo hipodenso de 9 mm en el lóbulo tiroideo derecho.

Impresión:
Examen sin evidencias de tromboembolismo pulmonar. Severo derrame pleural derecho, con atelectasia del lóbulo medio e inferior derecho. Aumento de tamaño de la aurícula derecha. Ateromatosis aortocoronaria. Fractura con insuficiencia de cuerpo vertebral de T12. Nódulo tiroideo derecho.